Descripción de hallazgos: Árbol traqueo-bronquial principal permeable. Pequeña imagen nodular traqueal endoluminal a derecha, de 5 mm. Dilataciones focales de vía aérea distal en lóbulo superior derecho y algunas bandas parenquimatosas, de aspecto cicatricial. Atelectasias subsegmentarias en lóbulo medio y basales izquierdas. Opacidades en vidrio esmerilado en el lóbulo inferior derecho, con algunas dilataciones focales de vía aérea distal. Quistes de aspecto enfisematoso en regiones medias y basales de ambos campos pulmonares. Escaso patrón septal liso basal derecho. Se observan algunos nódulos en el parénquima pulmonar, a mencionar: -Nódulo de 5 mm en lóbulo medio, (imagen 242) inespecífico. -Nódulo de 4 mm en lóbulo inferior izquierdo (imagen 280), inespecífico. -Nódulo de 5 mm, disposición subpleural, en lóbulo inferior derecho (imagen 175), inespecífico. -Nódulo de 5 mm, disposición subpleural, en lóbulo inferior izquierdo (imagen 204), inespecífico. Superficies pleurales y pericardio sin alteraciones. Corazón de tamaño normal. Grandes vasos mediastínicos de trayecto y calibre normales. Placas de ateroma, parcialmente calcificadas, en aorta, vasos supraaórticos y arterias coronarias. No se observan linfonodos mediastínicos aumentados de tamaño. Linfonodo paracardiaco derecho de 5 mm. Esqueleto torácico sin lesiones traumáticas ni infiltrativas evidentes.
Impresión: Opacidades en vidrio esmerilado basales derechas, que pueden tener un origen inflamatorio-infeccioso. Cambios de aspecto cicatricial en el lóbulo superior derecho. Leve enfisema pulmonar. Pequeños nódulos pulmonares bilaterales, inespecífico. Pequeña imagen nodular traqueal, de naturaleza indeterminada, estudiar en forma dirigida, de estimarse clínicamente. Ateromatosis aorto-coronaria.